TC de tórax
Hallazgos: Árbol traqueo-bronquial principal permeable. Leve engrosamiento de paredes bronquiales, con predominio en lóbulos inferiores. Atelectasias pasivas de ambos lóbulos inferiores, con derrame pleural leve bilateral adyacente, mayor a derecha. No se observa imágenes de condensación. En el segmento apicoposterior del lóbulo superior derecho, se identifica un nódulo sólido de 2 mm. (Imagen 32). Dos nódulos sólidos en el segmento apical del lóbulo superior izquierdo de 2 mm (Imagen 72) y de 3 mm (Imagen 69). Nódulos calcificados izquierdos de hasta 7 mm, benignos. Corazón de tamaño normal. Calcificaciones del anillo aórtico y de vasos coronarios. Leve derrame pericárdico. Tronco de la arteria pulmonar aumentado de calibre, mide 37 mm de diámetro. Resto de grandes vasos de calibre y trayecto conservados. Ateromatosis calcificada aórtica. No se observa linfonodos mediastínicos aumentados de tamaño. Cambios degenerativos en ambas articulaciones glenohumerales. En el cuerpo vertebral T5, T7 y T12, se identifica una imagen hipodensa con aumento del trabeculado en su interior, hallazgo que podría corresponder a hemangiomas. Esqueleto torácico sin lesiones traumáticas ni infiltrativas evidentes. Catéter venoso subclavio derecho, con extremo distal en vena cava superior.
Impresión diagnóstica: Atelectasias parciales bibasales y leve derrame pleural, mayor a derecha. Signos sugerentes de hipertensión pulmonar. Leve derrame pericárdico. Ateromatosis calcificada aórtica y de vasos coronarios. Posibles hemangiomas vertebrales.